TC de tórax

Hallazgos:
Tráquea y bronquios principales permeables. No se observa focos de condensación. No hay cambios en los pequeños nódulos pulmonares sólidos de menos de 3 mm. No han aparecido nuevos nódulos pulmonares. Superficies pleurales sin alteraciones. Corazón de tamaño normal. Persistencia del leve derrame pericárdico. Grandes vasos mediastínicos de trayecto y calibre normales. Tronco de la arteria pulmonar mide 21 mm. Se mantienen de similar tamaño las adenopatías subcarinales de 12 mm, la retrotraqueal de 6 mm (previo 7 mm), las paracardíacas derecha de 11 mm y la axilar derecha de 16 mm. No han aparecido otros linfonodos mayores de 10 mm. Esqueleto torácico sin lesiones destructivas ni infiltrativas evidentes. Cambios degenerativos en la columna dorsal. Reservorio de quimioterapia región pectoral izquierdo con catéter con extremo distal insinuado en vena cava superior. Tiroides aumentada de tamaño, pequeños nódulos hipodensos bilaterales, sin cambios.

Impresión:
Estabilidad del compromiso secundario de primario conocido, caracterizado por adenopatías mediastínicas y axilar derecha. Pequeños nódulos pulmonares bilaterales, inespecíficos, sin cambios. Bocio y nódulos tiroideos